TC DE TÓRAX

HALLAZGOS:
Traquea y bronquios principales permeables. Pulmones hipoinsuflados. Presentan aumento difuso de su densidad, posiblemente por la hipoinsuflación. En los lóbulos inferiores se observa septos interlobulillares engrosados, sugerentes de edema. Derrame pleural bilateral de escasa cuantía. Corazón de tamaño normal. Pericardio fino Aorta de calibre normal, con cambios ateromatosos difusos. No se observa linfonodos mediastinicos aumentados de volumen. Sonda transesofagica avanzada a estomago.